TC de tórax
Hallazgos: Examen técnicamente adecuado, con buena opacificación de la arteria pulmonar y sus ramas. No se observan defectos de llene en el árbol arterial pulmonar compatibles con trombos. Tronco de la arteria pulmonar de 22 mm de diámetro. Resto de los los grandes vasos mediastínicos de trayecto y calibre normal. Cámaras cardiacas de tamaño conservado, con relación VD/VI < 1. Sin derrame pericárdico. No se observan linfonodos mediastínicos aumentados de tamaño. Vía aérea central permeable. Focos de vidrio esmerilado en lóbulo inferior derecho, subpleural en segmento basal posterior y otro peribroncovascular en segmento superior. Atelectasia subsegmentaria del lóbulo inferior izquierdo. Pequeñas imágenes nodulares subpleurales con densidad de partes blandas bilaterales, las de mayor tamaño adyacente al lóbulo superior izquierdo de 7 mm (imagen 219, serie 1). Otra de 6 mm adyacente al segmento basal posterior derecho (imagen 448, serie 1), indeterminadas. Sin derrame pleural ni neumotórax. Esqueleto torácico sin lesiones de aspecto agresivo.
Impresión: Examen sin evidencias de tromboembolismo pulmonar. Focos aislados de vidrio esmerilado de posible origen inflamatorio-infeccioso y cuyo patrón es indeterminado para COVID-19. Imágenes nodulares subpleurales, indeterminadas.